Tomografía computada de tórax
Descripción de hallazgos: Tiroides aumentado difusamente de tamaño, ganglios infratiroídeos prominentes, con diámetros de entre 5 y 8 mm. Remanente tímico de tamaño normal para la edad. No observo adenopatías mediastínicas. Corazón y grandes vasos de calibre y trayecto normales. Las imágenes de abdomen superior no muestran evidencia de adenopatías a este nivel. Traquea y bronquios principales permeables. Pulmones bien expandidos, no exhiben imágenes de consolidación, nódulos, ni signos de linfangitis, tampoco observo derrame pleural o neumotórax.
Impresión: Bocio.